Hallazgos: Árbol traqueo-bronquial principal permeable. Derrame pleural bilateral, de leve menor cuantía que en estudio previo, asociado a atelectasias pasivas bilaterales, tambien de menor magnitud. No se observa neumotórax. La colección mediastínica inferior que se controla en el presente estudio ya no es evidente. Se observa un tubo de drenaje tipo pigtail ingresando por el sexto espacio intercostal izquierdo vía transdiafragmática, con su extremo distal en situación paraesofágica izquierda, en relación a la unión gastroesofágica. Se observa una pequeña burbuja aérea en relación a éste. Se ha retirado la sonda enteral. Resto del estudio sin variaciones significativas.